Tomografía computada de tórax
Antecedentes clínicos: Síndrome febril en estudio. TBC en tratamiento. Se compara con tomografía del 23 de Enero
Hallazgos: Ha disminuido el compromiso parenquimatoso y de la vía aérea al comparar con estudio previo. Actualmente se observan opacidades nodulares centrolobulillares distribuidas principalmente en la regiones medias y superiores de ambos pulmones, se observa también previamente. No han aparecido focos de condensación o lesiones cavitadas. En las regiones superiores se visualizan algunos nódulos que deben corresponder a granulomas residuales, de hasta 8 mm (imagen 79). No se observa derrame pleural. Aorta torácica y arteria pulmonar de calibre conservado. Corazón de tamaño normal. No se observan adenopatías hiliares o mediastínicas. Linfonodos cervicales inferiores y axilares normales. Incidentalmente en la región inferior del mediastino, adyacente a la ápex del VI, se observa un ovillo vascular que se relaciona y comunica con la arteria frénica dilatada y rama de arteria pulmonar del lóbulo superior izquierdo. No se observan lesiones óseas destructivas o infiltrativas.
Impresión diagnóstica: Tuberculosis pulmonar en tratamiento. Disminución del compromiso parenquimatoso y de la vía aérea distal al comparar con estudio anterior. Malformación vascular en el mediastino como hallazgo incidental.